Hallazgos:
Árbol tráqueo-bronquial principal permeable. No se observa focos de condensación. No han aparecido nódulos pulmonares. Material de sutura en la periferia del lóbulo superior derecho. Escasas opacidades reticulares subpleurales en bases pulmonares, inespecíficas y sin cambios. No se observa derrame pleural. Pericardio sin alteraciones. Corazón de tamaño normal. Grandes vasos mediastínicos de calibre y trayecto normales. No se identifica linfonodos mediastínicos aumentados de tamaño. Esqueleto óseo torácico sin lesiones infiltrativas ni destructiva evidentes.

Impresión:
Examen sin evidencia de diseminación torácica. Resto sin cambios.